INFORME DE TC DE TÓRAX
HALLAZGOS: Vía aérea principal permeable. Persisten nódulos en vidrio esmerilado del segmento posterior del LSD no presentan cambios significativos en densidad y tamaño (imágenes 80 y 93). Nódulo sólido de 5 mm del LID no ha variado de tamaño (imagen 161). No han aparecido otros nódulos sospechosos. Enfisema centrolobuillar moderado sin cambios. No se observa derrame pleural ni pericardico. Grandes vasos mediastínicos de calibre y trayecto conservado. Placas de ateromas cálcicos en el arco aórtico. Corazón de tamaño normal. Persiste nódulo de 18 mm, parcialmente calcificado, en la pared anterior del atrio izquierdo. No se identifican adenopatías hiliares, mediastínicas ni axilares. Tiroides de tamaño normal con nódulos a derecha e izquierda de hasta 5mm, sin cambios. Reservorio de quimioterapia en la región pectoral derecha, con catéter con extremo distal en VCS. No se identifican lesiones óseas traumáticas ni destructivas. Fractura consolidada del 10º arco costal anterior derecho.
IMPRESIÓN DIAGNÓSTICA: Estabilidad de los nódulos pulmonares respecto a estudio previo. Nódulo sólido de la aurícula izquierda sin cambios. Enfisema pulmonar centrolobulillar sin cambios.